DESCRIPCIÓN DE HALLAZGOS: Árbol traqueo-bronquial principal permeable. Pulmones adecuadamente insuflados, sin imágenes de condensación ni nódulos sospechosos. Nódulo sólido de 7 mm en el segmento anterior del lóbulo superior derecho, adyacente a la cisura menor, sugerente de un linfonodo intrapulmonar. Superficies pleurales y pericardio sin alteraciones. Corazón tamaño normal. Grandes vasos mediastínicos de trayecto y calibre normal. Leve dilatación de arterias bronquiales hasta 2.2 mm. No observo linfonodos mediastínicos aumentado de tamaño. Esqueleto torácico sin lesiones de aspecto agresivo. Secuelas de fracturas costales posteriores a izquierda. Reservorio de quimioterapia en tejido subcutáneo del hemitórax superior derecho, con extremo distal en vena cava superior. Pequeño nódulo hipodenso tiroideo izquierdo. Cambios quirúrgicos de esófago - entero anastomosis, sin masas ni colecciones.
IMPRESIÓN: Examen sin evidencia de diseminación torácica de primario conocido.